TOMOGRAFÍA COMPUTADA DE TÓRAX
HALLAZGOS: Tráquea y bronquios principales permeables. Bronquiectasias cilíndricas en los lóbulos inferiores. Pulmones bien insuflados, sin imágenes de condensación. Nódulos de hasta 3 mm bilaterales, la mayoría calcificados. No se observa otros nódulos. Superficies pleurales y pericardio sin alteraciones. Corazón de tamaño normal. Grandes vasos mediastínicos de trayecto y calibre normales. Ateromatosis aórtica y en el origen de arteria subclavia derecha, sin estenosis significativa. No se observa linfonodos mediastínicos aumentados de tamaño. Cambios degenerativos en columna dorsal. No se observa lesiones óseas traumáticas ni destructivas. Nódulo tiroideo derecho hipodenso de 9 mm.
IMPRESIÓN: Examen sin evidencia de metástasis de primario conocido. Pequeñas bronquiectasias bibasales. Ateromatosis aórtica. Nódulo tiroideo derecho.